Informe de TC de tórax
Descripción de hallazgos: Arteria pulmonar y sus ramas lobares y segmentarias permeables, de calibre y trayecto conservados, sin imágenes intraluminales sugerentes de trombos. Aorta de trayecto y calibre normales Cavidades cardíacas de características normales No observo linfonodos mediastinicos aumentados de tamaño. Tráquea y bronquios principales permeables. Condensación atelectasica bibasal, con leve derrame pleural bilateral. Pequeño nódulo de 7 mm en el segmento apico posterior del lóbulo superior izquierdo rodeado de vidrio esmerilado
Impresión diagnóstica: Examen negativo para TEP hasta ramas segmentarias. Condensaciones atelectásicas bibasales asociado a leve derrame pleural bilateral Pequeño nódulo pulmonar izquierdo inespecífico.